TC DE TÓRAX

DESCRIPCIÓN DE HALLAZGOS:
Árbol tráqueo-bronquial principal permeable. Nódulo ovalado de 12 mm de diámetro mayor en el segmento posterior del lóbulo superior derecho. Pulmones bien insuflados, sin focos de condensación. No se observa derrame pleural. Adenopatías mediastínicas paratraqueales y en ventana aorto-pulmonar y en la cadena mamaria izquierda de hasta 16 mm diámetro mayor. Grandes vasos mediastínicos de trayecto y calibre normal. Aorta con calcificaciones parietales. Corazón de tamaño normal. Múltiples adenopatías axilares izquierdas, con conglomerado que mide 18mm de diámetro menor. Nódulo espiculado en cuadrante súpero-medial de la mama izquierda, de 17mm de diámetro.

IMPRESIÓN:
Nódulo pulmonar derecho, que puede corresponder a una lesión secundaria.. Adenopatías mediastínicas. Nódulo espiculado mama izquierda. Adenopatías axilares.